TOMOGRAFÍA COMPUTADA DE TÓRAX

Antecedente clínicos de Ca testicular en control. Se dispone de tomografía computada previa del 29 de diciembre del 2017 para comparar. Hallazgos. Tráquea y bronquios de calibre normal, permeables. Parénquima pulmonar de volumen normal, presenta opacidades centrolobulillares en vidrio esmerilado asociada a mínimo enfisema. No se han agregado lesiones nodulares pulmonares. Persiste nódulo benigno de 2 mm lóbulo superior izquierdo. No hay evidencias de condensación ni derrame pleural. Corazón de tamaño normal. Arteria pulmonar de calibre normal. Aorta de calibre y trayecto normales, con placas de ateroma parcialmente calcificada en el cayado. Tronco vasculares supraaórticos de calibre normales. No se identifican adenopatías en mediastino. No se identifican lesiones óseas destructivas.

IMPRESIÓN:
Acentuada bronquiolitis respiratoria asociada a mínimo enfisema, entidades vinculadas al hábito tabáquico. Examen sin evidencia diseminación al tórax. No hay variación respecto del control previo.